Tomografía computada de tórax

Antecedentes:
Alteración de la motilidad esofágica. Raynaud. Disnea. Obs fibrosis pulmonar.

Hallazgos:
Tráquea y bronquios permeables, de calibre conservado. Opacidades lineales de aspecto atelectásico subsegmentario en las regiones basales. Foco de condensación de morfología nodular, de 22 mm en el segmento posterior del lóbulo superior derecho rodeado de un leve vidrio esmerilado. Pequeña opacidad nodulares peribronquiales en este mismo segmento y en la región apicoposterior izquierda. Engrosamiento pleural apical izquierdo parcialmente calcificado. No se observa derrame pleural. Aorta torácica y arteria pulmonar de calibre conservado. Placas de calcio en la pared aórtica. Corazón de tamaño normal. No se observan adenopatías hiliares o mediastínicas. Esófago torácico de grosor conservado, sin dilatación. No se observan adenopatías cervicales inferiores y/o axilares. Estructura ósea sin lesiones destructivas o infiltrativas.

Impresión:
Foco de condensación en el lóbulo superior derecho. Placa pleural izquierda parcialmente calcificada. Aterosclerosis aórtica.